TC de tórax

Hallazgos:
Aorta torácica de calibre y trayecto conservados en todos sus segmentos, sin evidencias de disección, hematoma ni aneurismas. Extensa enfermedad ateromatosa calcificada de la aorta y sus ramas principales. Orígenes de los troncos supraaórticos permeables, sin placas significativas. Origen del tronco celíaco, arteria mesentérica superior y arteria renal izquierda permeables, con algunas placas ateromatosas, que no determinan estenosis significativa. Origen de la arteria renal derecha con placa ateromatosa calcificada que compromete más del 70% de diámetro del lumen, hacia distal el vaso es amplio y se encuentra permeable. Gruesas calcificaciones en la válvula aórtica. Calcio score de la válvula aórtica: 889.6 UA. Placas de ateroma de arterias coronarias. Cambios de cirugía de revascularización miocárdica, con un by-pass aorto-circunflejo, otro by-pass de aorta a coronaria derecha y un tercero desde la arteria mamaria interna izquierda a la DA, todos ellos permeables. Un cuarto by-pass aórtico trombosado. No se observa defectos de llene en el árbol arterial pulmonar principal compatibles con trombos. Tronco de la arteria pulmonar de 29 mm de diámetro. Corazón aumentado de tamaño, con crecimiento de la aurícula izquierda, relación VD/VI < 1. Adelgazamiento focal apical del ventrículo izquierdo, con una imagen lineal hipodensa subendocárdica y con una pequeña saliente de perfil sacular de aproximadamente 14 x 9 mm. No se observa linfonodos mediastínicos aumentados de tamaño. Leve derrame pleural derecho y laminar a izquierda. Pericardio sin alteraciones. Árbol traqueo-bronquial principal permeable. Engrosamiento difuso de las paredes bronquiales. Algunas bronquiectasias cilíndricas en el lóbulo medio, el que se encuentra disminuido de volumen. Opacidades reticulares y en vidrio esmerilado de predominio periférico y basal, de mayor magnitud a derecha, con aisladas bronquiolectasias por tracción. No se observa panal. No se identifica imágenes de condensación ni nódulos sospechosos. Escaso enfisema paraseptal bibasal. Alambres de sutura esternales en línea media, continuos. No se observa lesiones óseas infiltrativas. Nódulos hipodensos tiroideos bilaterales, a izquierda con calcificaciones gruesas. Páncreas algo atrófico. El riñón derecho presenta adelgazamiento y discreto menor realce del parénquima.

Impresión diagnóstica:
Examen sin evidencias de lesión aortica aguda ni de tromboembolismo pulmonar. Pequeño aneurisma de aspecto secuelar isquémico en la región apical del VI. Ateromatosis aórtica y de arteria principales, con estenosis significativa en el origen de la arteria renal derecha. By-pass coronarios permeables. Signos de enfermedad pulmonar intersticial, con algunos elementos de fibrosis. Derrame pleural leve bilateral de mayor magnitud a derecha. Bronquiectasias y atelectasia parcial del lóbulo medio. Nódulos tiroideos. Signos de nefropatía crónica derecha.